Informe de TC de tórax

Hallazgos:
Persisten las numerosas imágenes nodulares de distribución preferentemente subpleural en los lóbulos superiores, sin cambios, todos ellos menores de 1 cm de diámetro. No han aparecido nuevos nódulos pulmonares. No se observa linfonodos mediastínicos aumentados de tamaño. Las estructuras vasculares mediastínicas no presentan alteraciones. Cámaras cardíacas de tamaño normal. No se observa derrame pleural. No se observa derrame pericárdico. En el esqueleto visible no se aprecia lesiones.